TC de tórax
Hallazgos: El árbol tráqueo bronquial principal se observa permeable. Campos pulmonares bien expandidos. Ateromatosis cálcica en el boton aortico. Nodulo pulmonar en segmento basal anterior del lóbulo inferior derecho, que mide 3 mm. Pequeña banda atelectásica subsegmentaria basal izquierda. Corazón de tamaño normal. No observo derrame pericárdico ni derrame pleural. No observo linfonodos mediastínicos aumentados de tamaño.
Impresión diagnóstica: Nodulo pulmonar derecha de naturaleza indeterminada.